Tomografía computada de tórax

Descripción de hallazgos:
Árbol traqueo-bronquial principal permeable. Pulmones sin imágenes de condensación ni nódulos. Finas bandas atelectásicas en la língula y segmento basal lateral del LID. Superficies pleurales y pericardio sin alteraciones. Corazón de tamaño normal. Grandes vasos mediastínicos de trayecto y calibre normales. No se observan linfonodos mediastínicos aumentados de tamaño. Masa de 35 mm con pequeña calcificación lineal en su interior en mama derecha. Nódulo hipodenso en lóbulo tiroideo izquierdo de 7 mm de diámetro. Esqueleto torácico sin lesiones traumáticas ni infiltrativas evidentes. Cambios degenerativos de la columna dorsal.

Impresión:
Examen sin hallazgos de diseminación endotorácica. Masa de mama derecha, concordante con antecedentes. Nódulo tiroideo izquierdo.